Informe de TC de tórax

Hallazgos:
Árbol traqueo bronquial principal permeable. Vasos mediastínicos de calibre y trayecto conservado. Pulmones adecuadamente insuflados, sin imágenes de condensación ni derrame pleural. No se observan nódulos pulmonares. No se observan linfonodos mediastínicos aumentados de tamaño. Corazón de tamaño normal. Algunas calcificaciones parietales aórticas.

Impresión diagnóstica:
Control de Ca de vía biliar, sin signos de diseminación intratorácica.